Descripción de hallazgos: Vía aérea principal permeable. Engrosamiento bilateral de las paredes bronquiales. Bronquiectasias cilíndricas y quísticas en LM y lóbulos inferiores, con algunos fenómenos de impactación mucosa de la vía aérea periférica. No se observa focos de condensación. Atelectasia parcial lingular. Algunas nódulos pulmonares bilaterales, menores de 5 mm. Nódulo de 8 mm paracisural derecho en lóbulo inferior. Patrón de atenuación en mosaico pulmonar bilateral, con áreas de menor densidad y menor número de estructuras vasculares, especialmente en lóbulos inferiores. Algunas imágenes quísticas pulmonares aisladas en lóbulos inferiores. No se observa derrame pleural. Grandes vasos mediastínicos permeables y calibre conservado. Corazón de tamaño normal. Calcificaciones en plano valvular aórtico y mitral. Calcificaciones parietales aórticas. Linfonodos mediastínicos de tamaño normal. Esqueleto torácico sin lesiones destructivas. Pequeñas secuelas traumáticas en arcos costales anteriores izquierdos.
Impresión: Bronquiectasias bilaterales. Signos de bronquiolitis constrictiva bilateral. Nódulos pulmonares bilaterales de naturaleza indeterminada. Ateromatosis aórtica y de troncos supraaórticos.